TC de tórax
Hallazgos: Vía aérea principal permeable. No se observa focos de condensación. Pequeño nódulo de 2 mm en el segmento apical del lóbulo superior derecho (imagen 59) y nódulo sólido de 5 mm lingular inferior (200). No se observa derrame pleural. Superficie pleural lisa. Grandes vasos mediastínicos permeables y de calibre normal. Placas de ateroma parcialmente calcificadas parietales aórticas. Corazón de tamaño normal, no se observa derrame pericárdico. No se identifica adenopatías. Cambios quirúrgicos de manga gástrica, con herniación por deslizamiento del fondo gástrico al tórax, lo que determina dilatación difusa del esófago torácico, con contenido líquido. Nódulo sólido mamario derecho, bien delimitado de 12 mm. Esqueleto torácico sin lesiones infiltrativas.
Impresión: Pequeños nódulos pulmonares de naturaleza indeterminada. Nódulo sólido mamario derecho. Ateromatosis aórtica. Hernia hiatal.